Informe de TC de tórax
Descripción de hallazgos: Examen técnicamente adecuado, con buena opacificación de la arteria pulmonar y sus ramas. No se observan defectos de lleno en el árbol arterial pulmonar compatibles con trombos. Tronco de la arteria pulmonar mide 22 mm. Cámaras cardíacas de tamaño conservado, con relación VD/VI < 1. Grandes vasos mediastínicos sin alteraciones. Placas calcificadas marginales en el arco aórtico, aorta descendente y origen de la arteria subclavia izquierda. Linfonodos mediastínicos de tamaño conservado. Derrame pleural laminar izquierdo, de menor magnitud que en estudio previo. No se identifica derrame pericárdico. Árbol traqueobronquial principal permeable. No se observan imágenes de condensación ni nódulos mayores de 5 mm. Atelectasia subsegmentaria basal izquierda. Esqueleto torácico sin evidencia de lesión infiltrativa ni traumática. Hernia hiatal por deslizamiento. Signos de daño hepático crónico asociado a leve moderada ascitis, de similar magnitud que en estudio previo.
Impresión diagnóstica: Examen sin evidencias de tromboembolismo pulmonar. Mínimo derrame pleural laminar izquierdo, de menor magnitud que en estudio previo, asociado a atelectasia subsegmentaria. Ateromatosis aórtica y de vasos supraaórticos. Hernia hiatal por deslizamiento. Signos de daño hepático crónico asociado a leve ascitis.